TC de tórax
Hallazgos: Vía aérea principal de calibre normal, permeable. Enfisema paraseptal, bilateral, de predominio en lóbulos superiores. No se observan focos de condensación. En el segmento superior del lóbulo inferior izquierdo, se observa un quiste de contenido aéreo de 29 mm de diámetro, con engrosamiento focal de su pared de 12 mm de espesor, de contorno espiculado y generando discreta retracción de la cisura (imagen 162). Superficies pleurales sin alteraciones. Adenopatías subcarinales de hasta 15 mm, para traqueal superior derecha de 18 mm. Ateromatosis de la aorta. Esqueleto torácico sin lesiones destructivas. Espondilosis multisegmentaria dorsal baja.
Impresión diagnóstica: Quiste de contenido aéreo con engrosamiento nodular espiculado de su pared sospechoso de lesión pulmonar neoplásica. Adenopatías mediastínicas Enfisema pulmonar. Ateromatosis aórtica.